Informe de TC de tórax

Hallazgos:
Árbol traqueo-bronquial principal permeable. Algunos nódulos centrolobulillares en ambos ápices, sin cambios respecto a examen previo, compatibles con bronquiolitis respiratoria. Persiste opacidad lineal de 3 mm en el segmento basal posterior del lóbulo inferior izquierdo (imagen 102), sugerente de linfonodo. Leve enfisema centrolobulillar en ambos ápices. Retículo y septos engrosados en el segmento anterior del lóbulo superior derecho y en el segmento lateral del lóbulo medio, asociado a engrosamiento cutáneo mamario derecho compatible con cambios post radioterapia. Tenue vidrio esmerilado en el aspecto posterior de ambos campos pulmonares, inespecífico, sin cambios respecto a examen previo. Superficies pleurales y pericardio sin alteraciones. Corazón de tamaño normal. Calcificaciones coronarias. Grandes vasos mediastínicos de trayecto y calibre normales. No se observan linfonodos mediastínicos aumentados de tamaño. Esqueleto torácico sin lesiones traumáticas ni infiltrativas evidentes. Nódulos mamarios bilaterales de hasta 11 mm. presentes en estudio previo, sin cambios.

Impresión:
Enfisema centrolobulillar. Cambios post actínicos en pulmón derecho. Ateromatosis cálcica coronaria.